TOMOGRAFÍA COMPUTADA DE TÓRAX

HALLAZGOS:
Múltiples micronódulos pulmonares bilaterales de distribución al azar. No se observa imágenes de condensación ni masas. No hay derrame pleural ni neumotórax. Grandes vasos mediastínicos de calibre normal y permeables, con calcificaciones parietales en el arco aórtico. Corazón de tamaño normal, sin derrame pericárdico. No hay adenopatías hiliares ni mediastínicas. Algunas adenopatías axilares bilaterales de hasta 11 mm. Glándula tiroides de tamaño normal, con nódulo en el lóbulo tiroideo derecho de 15 mm. Nódulo paratiroideo derecho de 10 mm. En los segmentos visibles del abdomen se observa el hígado y bazo aumentados de tamaño. Adenopatía de 11 mm retroperitoneal paraaórtica. Adenopatia paracardíaca derecha de 7 mm. El estudio en ventana ósea muestra una lesión lítica con componente de partes blandas del 6° arco costal posterior izquierdo que mide aproximadamente 4,2 cm.

IMPRESIÓN:
Micronódulos pulmonares de distribución al azar. Los principales diagnósticos diferenciales incluyen metástasis de diseminación hematógena vs TBC miliar. Lesión lítica con componente de partes blandas del 6° arco costal izquierdo. Nódulo tiroideo derecho que se sugiere estudiar con ecografía. Nódulo paratiroideo derecho, probablemente un adenoma. Adenopatías axilares y retroperitoneales. Hepato esplenomegalia.